DESCRIPCIÓN DE HALLAZGOS: Árbol tráqueo-bronquial principal permeable. Grandes vasos mediastínicos de trayecto y calibre normal. Pulmones bien insuflados, sin imágenes de condensación. Pequeño nódulo pulmonar en el segmento basal lateral del lóbulo inferior derecho de 4 mm. No se observa derrame pleural ni neumotórax. No se observa linfonodos mediastínicos aumentados de tamaño. Corazón de tamaño normal. Esqueleto toráxico sin alteraciones.
IMPRESIÓN: Nódulo pulmonar en LID de naturaleza indeterminada.